Informe de TC de tórax

Hallazgos:
La lesión que motiva el examen corresponde a una lesión ovalada, bien delimitada de 9.5 x 5.3 cm ubicada en el espesor del músculo serrato en la pared torácica derecha, que presenta una densidad bastante homogénea en rango de tejido adiposo, sólo interrumpida por algunas estrías de tejido muscular en su extremo más caudal, no se observa realce significativo ni areas nodulares en esta lesión. No se observa extensión intratorácica. Arbol traqueo bronquial principal permeable. Parénquima pulmonar de transparencia conservada, no observo nódulos ni áreas de condensación. No hay adenopatías mediastínicas. Aorta y arteria pulmonar de calibre normal. Corazón de tamaño normal. No hay alteraciones pericárdicas. No observo derrame pleural ni pericárdico. En forma incidental se observa en los cortes que incluyen abdomen una pequeña imagen calcificada en el fondo vesicular, que podría corresponder a un cálculo.

Impresión diagnóstica:
Lesión de estirpe lipomatosa, homogenea, de la pared torácica derecha, dado su gran tamaño no es posible descartar componente sarcomatoso. Pequeña imagen calcificada intravesicular ¿Colelitiasis? Se sugiere estudiar dirigidamente con ultrasonido.